TC de tórax
Hallazgos: Artefactos de movimiento que degradan la calidad de la imagen. Adecuada opacificación de la arteria pulmonar y sus ramas. No se observan defectos de llene en el árbol arterial pulmonar. Tronco de la arteria pulmonar dilatado, mide 34 mm de diámetro transverso. Restantes vasos del mediastino de calibre normal, permeables. Ateromatosis aórtica cálcica. Cardiomegalia. Hipertrofia del ventrículo izquierdo. Dilatación de la aurícula izquierda de hasta 80 mm. Relación VD/VI menor a 1. No se observa focos de condensación ni nódulos sospechosos. Bandas atelectásicas basales bilaterales. No se identifican engrosamientos ni derrame pleural. Adenopatía paratraqueal de hasta 13 mm. Esqueleto torácico sin alteraciones significativas. Calcificaciones esplénicas.
Impresión diagnóstica: Dilatación del tronco de la arteria pulmonar, sugerente de hipertensión pulmonar. Cardiomegalia, con hipertrofia del ventrículo izquierdo y dilatación de la aurícula ipsilateral. Ateromatosis aórtica cálcica.